TC de tórax
Descripción de hallazgos: Extensa condensación que compromete casi la totalidad del lóbulo superior izquierdo, de densidad heterogénea, con áreas hipodensas sugerentes de necrosis, de aspecto expansivo, que se extiende hacia la región hiliar y al mediastino medio ipsilateral, comprometiendo las paredes bronquiales, con disminución de calibre del bronquio lobar inferior y amputación del bronquio lobar superior ipsilateral. Dicha lesión además compromete las ramas arteriales pulmonares para dicho lóbulo, así como de la vena pulmonar superior izquierda. El compromiso parenquimatoso además se extiende a la región peribroncovascular central del lóbulo inferior izquierdo. Leve a moderado derrame pleural izquierdo. Tres nódulos pulmonares en el lóbulo inferior izquierdo con halo en vidrio esmerilado, dos de ellos cavitados, el mayor de 10 mm. Tráquea y vía aérea del pulmón derecho permeables, con leve engrosamiento de sus paredes. Extenso enfisema centrolobulillar y paraseptal bilateral. Aorta y tronco de la arteria pulmonar de calibre normal y permeables. Corazón de tamaño conservado. Linfonodos mediastínicos subcarinales, paratraqueales, superiores e inferiores izquierdos y supraclaviculares izquierdos de hasta 11 mm. Aerobilia y diltación de vía biliar extrahepática hasta 10 mm.
Impresión: Condensación pulmonar izquierda de aspecto neoplásico, con extensión al mediastino e hilio ipsilateral y compromiso de bronquio y estructuras vasculares del lóbulo superior. Nódulos pulmonares izquierdos que pueden corresponder a implantes secundarios. Derrame pleural izquierdo. Adenopatías mediastínicas. Extenso enfisema pulmonar.